Tomografía computada de tórax
Descripción de hallazgos: Árbol traqueo-bronquial principal permeable. No se observa imágenes de condensación ni nódulos sospechosos. Finas bandas atelectásicas bibasales, mayores a derecha. Superficies pleurales y pericardio sin alteraciones. Corazón de tamaño normal. Grandes vasos mediastínicos de calibre y trayecto conservados. No se identifica linfonodos mediastínicos mayores a 3 mm. No se observa lesiones óseas infiltrativas ni destructivas.
Impresión diagnóstica: Sin hallazgos significativos.